TOMOGRAFÍA COMPUTADA DE TÓRAX

DESCRIPCIÓN DE HALLAZGOS:
Examen limitado por ausencia de medio de contraste. Árbol tráqueo-bronquial principal de calibre normal y permeable. Pulmones bien insuflados, sin condensación ni nódulos. Bronquiectasias y bronquiolo ectasias de predominio en lóbulo medio, asociado a bandas atelectásicas subsegmentarias ipsilaterales y basales izquierdas. Opacidad en banda en segmento superior del lóbulo inferior izquierdo. No hay derrame pleural ni neumotórax. Catete venoso central izquierdo con extremo distal en vena cava superior. No se identifican colecciones circundantes Aorta toráxica, troncos arteriales supra aorticos y arteria pulmonar de calibre normales. Corazón de tamaño normal, sin derrame pericardico. No se observa linfonodos mediastínicos mayores a 10 mm.

IMPRESIÓN:
Bronquiectasias pulmonares derechas.